HALLAZGOS: Árbol tráqueo-bronquial principal permeable. Grandes vasos mediastínicos de trayecto y calibre normal. Engrosamiento pleural bilateral, a izquierda en placas, algunas de ellas parcialmente calcificadas compatible con enfermedad pleural relacionada al asbesto. A derecha este engrosamiento es difuso, concentrico e irregular y se asocia a discreto derrame pleural. En la región lateral se evidencia destrucción del cuerpo de la septima costilla, con imagen de partes adyacente. El pulmón derecho se observa disminuido de volumen, con una masa sólida, ovalada, de bordes parcialmente definido en el lóbulo medio, con calcificaciones en su interior, de 3,7 x 1,7 cm, la que genera retracción e incurvación de estructuras broncovasculares del parénquima pulmonar adyacente. En el segmento medial del lóbulo medio, de ubicación subpleural, se identifica Bronquiectasias cilíndricas en la língula con impactación mucosa. Bandas atelectásicas bibasales. Adenopatía paratraqueal izquierda de 11 mm. de diámetro menor. Corazón de tamaño normal. Lesiones renales derechas, de aspecto quístico.
IMPRESIÓN: Enfermedad pleural relacionada al asbesto. Engrosamiento pleural difuso derecho sospechoso de un mesotelioma. Masa subpleural en lóbulo medio con aspecto de una atelectasia redonda. Adenopatía paratraqueal izquierda Lesiones renales derechas, de aspecto quístico